TC de tórax

Hallazgos:
Árbol tráqueo-bronquial principal permeable. Grandes vasos mediastínicos de trayecto y calibre normal. Pulmones bien insuflados, sin imágenes de condensación. Banda atelectasica en el segmento inferior de la lingula que se corresponde con la imagen nodular visible en radiografia. En el segmento basal posterior del lóbulo inferior derecho se observa banda atelectasica subsegmentaria asociada a opacidad nodular subpleural de 19mm. Dos nódulos de 3 y 2 mm en el segmento posterior del lóbulo superior derecho. Dos Nódulos tenues de 4 y 3mm en el segmento superior del lóbulo inferior derecho. Nódulo de 3 mm en el segmento apicoposterior del LSI. Nódulo de 6 mm en el segmento basal lateral del LII. No se observa derrame pleural. No se observa linfonodos mediastínicos aumentados de tamaño. Corazón de tamaño normal.

Impresión:
Bandas atelectasicas bibasales de aspecto cicatricial, la derecha asociada a imagen nodular de naturaleza indeterminada. Nódulos pulmonares de naturaleza indeterminada.